Informe de TC de tórax

Hallazgos:
Muy escaso remanente tímico, sin evidencia de masas a este nivel. No observo adenopatías mediastínicas. Corazón y grandes vasos de calibre y trayecto normales. Tráquea y bronquios principales permeables, secreciones ocupando la luz de bronquio segmentario basal medial del LID. Numerosas densidades centrolobulillares multifocales, con predominio en el LSD, compatible con bronquiolitis. Derrame pleural bilateral de leve cuantía, algo mayor a derecha, sin signos de encapsulamiento.

Impresión diagnóstica:
Sin evidencia de masas o hiperplasia del timo. Múltiples focos de bronquiolitis, de predominio en LSD. Derrame pleural bilateral de leve cuantía.